Hallazgos:
Se obtuvo buena representación del tronco y las ramas de la arteria pulmonar. No se observa defectos de llenado sugerentes de trombo en arteria pulmonar y sus ramas principales. Calibre del tronco de la arteria pulmonar alcanza 2,2 cm. Pulmones adecuadamente insuflados. No se observan focos de condensación pulmonar ni derrame pleural. Imágenes de aspecto hipoventilatorio en el aspecto posterior de ambas bases. La relación entre el diámetro del ventrículo derecho y el ventrículo izquierdo es menor a 1. Cavidades cardiacas de tamaño conservado. No se observa derrame pericárdico. Tenue engrosamiento pericárdico , inespecifico. Linfonodo pre cardiaco de 8 mm. No se observa linfonodos mediastínicos mayores de 10 mm de diámetro así como tampoco derrame pleural. Aorta y ramas principales de calibre conservado, permeables. A nivel del parénquima pulmonar no observo focos de condensación.

Impresión:
Examen negativo para TEP.